TC de tórax
Descripción de hallazgos: Vía aérea central permeable. No se observa focos de condensación. Nódulo sólido de 4 mm en el segmento lateral del lóbulo medio (imagen 169) y otro nódulo subpleural de 5 mm en el segmento basal posterior del lóbulo inferior derecho (imagen 208), ambos sin cambios. No han aparecido nuevos nódulos. Fina banda atelectásica subsegmentaria de la língula. No se observa derrame pleural. Corazón de tamaño normal. Pericardio fino. Grandes vasos mediastínicos de trayecto calibre habitual. Pequeña placa de ateroma cálcica en el arco aórtico. Adenopatía hiliar derecha de 7 mm. No se observan adenopatías, mediastínicas ni axilares. Engrosamiento del plano cutáneo de la mama izquierda, asociado a opacidades densas en el tejido glandular, en contexto de neoplasia conocida, sin cambios. Reservorio de quimioterapia en el espesor del tejido celular subcutáneo de la región pectoral derecha con extremo distal en vena cava superior. Alteración de la estructura ósea, especialmente en cuerpos vertebrales y múltiples lesiones osteoblásticas en los cuerpos vertebrales de T1, T2, T4, T5, T11, L1, noveno arco costal posterior derecho, manubrio esternal y tercio proximal de la clavícula izquierda, sin variaciones significativas. Fractura antigua del 10ª arco costal posterior izquierdo.
Impresión diagnóstica: Lesión neoplásica mamaria izquierda conocida sin variaciones significativas. Estabilidad de las múltiples lesiones en el esqueleto torácico, compatibles con implantes secundarios. Nódulos pulmonares derechos de naturaleza indeterminada, sin cambios. Ateromatosis aórtica.